TC de tórax

Hallazgos:
Tráquea y bronquios: permeables, con engrosamiento difuso de paredes bronquiales. Parénquima: aumento de la condensación en el lóbulo superior derecho, con zonas excavadas y mínimas áreas en vidrio esmerilado. Disminución de las áreas excavadas en la condensación del segmento basal anterior derecho y de las condensaciones nodulares en el lóbulo superior izquierdo. Pleura: leve derrame bilateral, sin signos de loculación. Vasos mediastínicos: de trayecto y calibre conservado. El tronco de la arteria pulmonar mide 29 mm. Ateromatosis del arco aórtico y la aorta descendente. Esófago: normal. Corazón y pericardio: normales. Linfonodos: a nivel de mediastino han aumentado levemente de tamaño, el mayor, prevascular, mide 16 mm en su eje corto. Los linfonodos cervicales se mantienen sin cambios significativos. Estructura ósea: espondilosis dorsal, no se observan lesiones destructivas. Pared torácica: sin alteraciones.

Impresión:
Neumonía multifocal excavada que compromete los lóbulos superior e inferior derechos y el lóbulo superior izquierdo, de mayor extensión que en estudio anterior. Derrame pleural bilateral leve.